Descripción de hallazgos:
Árbol traqueo bronquial principal permeable. Pulmones hipoinsuflados. Atelectasia de segmentos basal posterior y basal lateral de los lóbulos inferiores, algo mayor a derecha. Opacidades en vidrio esmerilado en el lóbulo superior derecho. No se observa nódulos sospechosos. Leve derrame pleural bilateral mayor a derecha. Pericardio sin alteraciones. Corazón aumentado de tamaño, a expensas de la aurícula izquierda. Ateromatosis cálcica de arterias coronarias. Calcificaciones en anillo mitral. Grandes vasos mediastínicos de trayecto y calibre normales. Placas parietales calcificadas de aorta y troncos supraaórticos. No se observa linfonodos mediastínicos aumentados de tamaño. Esqueleto torácico sin lesiones de aspecto agresivo. Osificación heterotópica alargada de 35 mm intermuscular dorsolateral derecha, por debajo del vértice de la escápula. Pequeña hernia hiatal por deslizamiento.

Impresión diagnóstica:
Leve derrame pleural bilateral asociado a atelectasias bibasales. Cardiomegalia con crecimiento de la aurícula izquierda y signos de valvulopatía mitral. Ateromatosis aortocoronaria.